Hallazgos: Árbol traqueo-bronquial principal permeable. No se observa imágenes de condensación ni nódulos pulmonares sospechosos. Persisten los signos de una enfermedad pulmonar intersticial caracterizado por retículo, vidrio esmerilado y bronquiectasia por tracción, que ha aumentado al comparar con estudios previos. Se ha desarrollado panalización en la región basal derecha. Mínimo derrame pleural derecho. Pericardio sin alteraciones. Corazón de tamaño normal. Grandes vasos mediastínicos de calibre y trayecto conservados. Ateromatosis calcificada aortocoronaria y de vasos supraaórticos. Adenopatía paratraqueal izquierda baja de 12 mm. Adenopatía paraesofágica derecha de 11 mm. . Pequeños linfonodos paracardíacos de hasta 8 mm. No se identifican otros linfonodos mediastínicos mayores a 10 mm. No se observan lesiones óseas infiltrativas ni destructivas. Cambio degenerativo de columna dorsolumbar. Pequeño nódulo tiroideo derecho calcificado. Reservorio quimioterapia parcialmente visualizado en región pectoral derecha con extremo distal del catéter en vena cava superior.
Impresión: Enfermedad pulmonar difusa fibrosante con signos de progresión respecto a estudios previos. Adenopatías mediastínicas paratraqueal izquierda y periesofágica. Mínimo derrame pleural derecho. Ateromatosis calcificada aortocoronaria y de vasos supraaórticos.